TC de tórax

Descripción de hallazgos:
Árbol traqueobronquial principal permeable. Bronquio levemente engrosados con algunas bronquiectasias por tracción. Parénquima pulmonar con imágenes de vidrio esmerilado, acompañado de panal de abeja de predominio periférico, sin un predominio en el eje cefalocaudal. No se observan nódulos sospechosos. Superficies pleurales y pericardio sin alteraciones. Corazón de tamaño normal. Grandes vasos mediastínicos de trayecto y calibre normales. Adenopatías paratraqueal inferior izquierda y subaórticas. No se aprecia lesiones óseas traumáticas ni destructivas.

Impresión:
Signos de enfermedad pulmonar difusa con elementos de fibrosis